TC de tórax
Hallazgos: Árbol traqueo-bronquial principal permeable. Pequeña área focal de dilatación bronquial en el lóbulo medio. No se observan imágenes de condensación ni nódulos sospechosos. Bandas atelectásicas lineales bibasales. Superficies pleurales y pericardio sin alteraciones. Corazón de tamaño normal. Grandes vasos mediastínicos de trayecto y calibre normales. Ateromatosis aorto-coronaria. No se observan linfonodos mediastínicos aumentados de tamaño. Pequeñas lesiones escleróticas agrupadas, de aspecto no agresivo, en el cuerpo vertebral de T11. Cambios degenerativos dorsales.
Impresión diagnóstica: Examen sin evidencia de diseminación torácica. Atelectasias lineales bibasales. Ateromatosis aortocoronaria.